Informe de TC de tórax

Hallazgos:
Tráquea y bronquios fuentes permeables. Grandes vasos mediastínicos de calibre y trayecto conservado. Pulmones bien insuflados. No se observan condensaciones ni nódulos. Corazón de tamaño conservado. No se observan linfonodos mediastínicos aumentados de tamaño. No se observa derrame pleural ni neumotórax. Calcificaciones parietales a nivel del arco aórtico.

Impresión:
Examen sin hallazgos de significado patológico.